TC de tórax
Hallazgos: Árbol tráqueo-bronquial principal permeable. No se observan imágenes de condensación. Nódulo subpleural de 3mm en segmento basal lateral lóbulo inferior izquierdo. No se observa derrame pleural. Grandes vasos mediastínicos de trayecto y calibre normal. Placas de ateroma calcificadas en arco aórtico. No se observan linfonodos mediastínicos aumentados de tamaño. Corazón de tamaño normal.
Impresión: Examen sin evidencias de diseminación torácica. Ateromatosis cálcica de arco aórtico.